HALLAZGOS: Tubo endotraqueal a 3,5 cm de la carina. Catéter venoso central con extremo distal en vena cava superior. Sonda enteral avanzada a abdomen. Focos de condensación en el LSD, predominantemente en segmento apical, asociados a áreas de vidrio esmerilado. A izquierda se observa predominio de vidrio esmerilado en segmento apicoposterior y língula. Condensación en el segmento superior del LII. Leve engrosamiento peribronquial. Condensación atelectásica a nivel de subsegmentos basales posteriores. Leve derrame pleural bilateral, de mayor cuantía a derecha. No se observan nódulos pulmonares o masas sospechosas. Vasos mediastínicos de calibre conservado. La arteria pulmonar mide 29 mm, la aorta ascendente 32 mm y la descendente 31 mm.Calcificaciones parietales aorticas y coronarias. Corazón aumentado de tamaño. Pericardio sin alteraciones. Adenopatía subcarinal de 11 mm de diámetro menor y peribronquial derecha de 10 mm. Fractura del cuerpo vertebral T4 con masa de partes blandas que se proyecta hacia el canal raquideo. Fractura costal y de apofísis transversa de T7
IMPRESIÓN DIAGNÓSTICA: Foco de condensación en LSD y areas de vidrio esmerilado en forma bilateral que pueden ser de origen iinfeccioso. Leve derrame pleural bilateral con condensaciones atelectásicas subsegmentarias bibasales. Cardiomegalia. Ateromatosis cálcica de aorta y arterias coronarias. Metástasis de cuerpo vertebral dorsal. Fractura de arco costal y apofisis transversa de T7.